TC de tórax
Hallazgos: Tráquea y bronquios principales permeables, de calibre normal. Escasas secreciones traqueales. Extensas opacidades en vidrio esmerilado en todos los lóbulos pulmonares y de predominio periférico, con focos de condensación en el aspecto posterior de ambos lóbulos inferiores. Superficies pleurales y pericardio sin alteraciones. Grandes vasos mediastínicos de trayecto y calibre normal. Corazón de tamaño normal. Calcificaciones en vasos coronarios. No se observa linfonodos mediastínicos mayores de 10 mm. Esqueleto torácico sin lesiones infiltrativas ni traumáticas evidentes. Hernia hiatal por deslizamiento. Leve ginecomastia bilateral.
Impresión: Hallazgos descritos altamente sospechosos de Neumonía Covid 19. Enfermedad ateromatosa de vasos coronarios. Hernia hiatal.